TC de tórax
Hallazgos: Porciones valorables de la vía aérea principal permeables y de calibre conservado. Nódulo pulmonar sólido de 7 mm periférico en el segmento superior del lóbulo inferior derecho (imagen 45). No se observa focos de condensación. Leve enfisema pulmonar paraseptal. La aorta ascendente mide 41 mm. Calcificaciones parietales aórticas. Corazón de tamaño conservado. No se observa derrame pericárdico. El origen de las arterias coronarias es normal. Índice de calcio es de 0 UA. No se observa adenopatías. Algunos linfonodos mediastínicos calcificados. Porciones visibles del esqueleto torácico sin lesiones destructivas.
Impresión diagnóstica: Score de calcio de 0 UA. Nódulo pulmonar del lóbulo inferior derecho, de naturaleza indeterminada. Leve dilatación de aorta ascendente. Ateromatosis aórtica. Leve enfisema pulmonar.